Tomografía computada de tórax

Hallazgos:
Examen técnicamente adecuado, con opacificación apropiada de la arteria pulmonar y sus ramas. No se observan defectos de llene en la circulación pulmonar que sugieran trombos. Corazón levemente aumentado de tamaño, con dilatación del ventrículo izquierdo. Relación VD/VI < 1. Aorta descendente dilatada, mide 45 mm de diámetro. Vena cava superior de calibre normal. Ateromatosis aórtica, de arterias coronarias y troncos arteriales supraórticos. Cambios postquirúrgicos de revascularización coronaria. Árbol traqueo-bronquial principal permeable. Prácticamente la totalidad de las áreas de vidrio esmerilado bilaterales presentan aumento de densidad con tendencia a formar focos de condensación. Algunas imágenes de patrón perilobulillar y respeto subpleural Algunos quistes pulmonares de hasta 8 mm en el lóbulo superior derecho. Superficies pleurales y pericardio sin alteraciones. No se observan linfonodos mediastínicos aumentados de tamaño. Esqueleto torácico sin lesiones de aspecto agresivo. Alambres de esternotomía continuos. Colecistolitiasis calcificada, nefrolitiasis derecha con signos de nefropatía crónica y quistes de aspecto simple renales izquierdos descritos, sin cambios. Colección líquida peripancreática sin variaciones ¿pseudoquiste?.

Impresión:
No se observan signos de tromboembolismo pulmonar. Aumento de densidad de las opacidades pulmonares bilaterales con algunos hallazgos que recuerdan a la neumonía organizada. Cardiomegalia leve con dilatación del ventrículo izquierdo. Dilatación de la aorta ascendente. Ateromatosis aortocoronaria y supraórtica.